TOMOGRAFÍA COMPUTADA DE TÓRAX
HALLAZGOS: Árbol traqueo-bronquial principal permeable. Engrosamiento difuso de las paredes bronquiales y algunas imágenes de impactación mucosa. Pulmones adecuadamente insuflados, sin imágenes de condensación. Opacidades reticulares en relación a osteofitos prominentes y retículo subpleral en la porción declive del lóbulo inferior derecho. Imagen quística enfisematosa de 25 mm en el aspecto medial del segmento basal posterior del lóbulo inferior derecho, sin cambios. Atelectasias subsegmentarias bibasales. Nódulo pulmonar sólido de 5 mm en el segmento basal posterior del lóbulo inferior derecho (imagen 183). No se identifica derrame pleural. Corazón de tamaño normal. Pericardio sin alteraciones. Grandes vasos mediastínicos de trayecto y calibre normales. No se observan linfonodos mediastínicos aumentados de tamaño. Esqueleto torácico sin lesiones traumáticas ni infiltrativas evidentes. cambios degenerativos de la columna dorsal. Aumento de tamaño difuso de la glándula tiroides.
IMPRESIÓN: Signos inflamatorios bronquiales. Nódulo pulmonar basal derecho, sin cambios. Bocio leve.